Informe de TC de tórax

Hallazgos:
Vía aérea principal permeable. No se observan imágenes de condensación. Persiste opacidad en vidrio esmerilado en segmento anterior del lóbulo derecho, de 12 mm, sin variaciones significativas respecto a estudio previo. Pequeños nódulos pulmonares derechos de hasta 2 mm, sin cambios. No se observa derrame pleural ni neumotórax. Grandes vasos mediastínicos de trayecto y calibre conservados. Corazón de tamaño normal. Linfonodos paratraqueales superiores izquierdos de 7 mm de diámetro en el eje menor.

Impresión:
Nódulo pulmonar en vidrio esmerilado persistente, sospechoso de lesión neoplásica. Pequeño nódulo pulmonar derecho de naturaleza indeterminada.